Hallazgos:
Traquea y bronquios principales permeables. Extenso compromiso pulmonar difuso caracterizado por opacidad reticular fina, bronquiolectasia por traccion, quistes subpleurales y areas de panalizacion, bilateral, de predominio periférico y basal. Quiste pulmonar de 19mm en el segmento superior de la língula. Superficies pleurales lisas, sin derrame. Grandes vasos mediastinicos de trayecto y calibre normal. Corazon de tamaño conservado. Periocardio sin alteraciones. Placas de ateroma calcificadas en arco aortico y arterias coronarias. Adenopatias paratraqueales inferiores y subcarinales, que miden hasta 16 mm.

Impresión:
Enfermedad pulmonar difusa fibrosa, con patron consistente con UIP. Ateroesclerosis de arco aortico y arterias coronarias.